Hallazgos:
Vía aérea principal permeable. Focos de condensación y atelectasias bibasales. Leve engrosamiento septal pulmonar bilateral y del intersticio axial, mayor en lóbulos superiores. Nódulo sólido de 7 mm en el segmento lateral del lóbulo medio. Dos nódulos de 4 mm en segmento basal posterior del lóbulo inferior derecho. Nódulo de 8 mm paracisural izquierdo. Leve derrame pleural bilateral. Imagen quística con contenido aéreo paravertebral inferior derecha, que impresiona ubicada en el mediastino posterior, que mide aproximadamente 9 x 3.8 x 4.7 cm, de pared fina, sin evidente comunicación con el árbol bronquial ni con el esófago, que impronta el pulmón derecho y la aurícula izquierda. Grandes vasos mediastínicos de trayecto y calibre normales. Corazón de tamaño conservado. Mínima cantidad de líquido pericárdico. Linfonodos supraclaviculares, paratraqueales superiores e inferiores bilaterales, paracardiacos derechos, periesofágicos e hiliares bilaterales aumentados de tamaño hasta 11 mm. Nódulo tiroideo derecho de 7 mm. Imagen nodular sólida lobulada de 11 mm en la región mamaria izquierda. Lesiones focales hepáticas hipodensas, con aspecto quístico. Dilatación focal de vía biliar intrahepática en el segmento V. La vía biliar extrahepatica mide hasta 14 mm, afinándose hacia distal.

Impresión:
Focos de condensación y atelectasia bibasales. Leve derrame pleural bilateral. Algunos signos de edema intersticial pulmonar. Lesión quística con contenido aéreo paravertebral derecha. Pequeños nódulos pulmonares bilaterales de naturaleza indeterminada. Linfonodos hiliares, mediastínicos y supraclaviculares aumentados de tamaño. Nódulo sólido en región mamaria izquierda.